Tomografía computada de tórax

Hallazgos:
Vía aérea permeable con imagen ovalada en traquea, adyacente a carina, compatible con secreciones. Han disminuido la extensión de los focos de condensación a derecha a casi ha regresado la condensación del LII. La condensación del LSD tiene imágenes hipodensas de necrosis y cavitación en su interior, similar al estudio previo. Han disminuido también las áreas de vidrio esmerilado bilateral. Se ha resuelto el derrame pleural izquierdo. Persiste derrame pleural moderado a derecha, con imagen biconvexa hacia apical, compatible con loculación. No se observa engrosamiento pleural destacado. Superficie pericárdica sin alteraciones. Grandes vasos mediastínicos de trayecto y calibre normal. No se observan adenopatías mediastínicas. Sonda enteral llegando a estómago. Catéter venoso derecho con su extremo distal en insinuado en vena cava superior.

Impresión:
Neumonia necrotizante con disminución de los focos de condensación al comparar con estudio previo. Derrame pleural derecho con signos de loculación ¿Complicado?